Hallazgos:
Tráquea y bronquios de calibre normal, permeables. Nódulos calcificados derechos, benignos. No se han agregado lesiones nodulares pulmonares ni áreas de condensación. Moderado derrame pleural izquierdo. No se identifica nódulos pleurales ni signos de loculación. Atelectasia de lóbulo inferior izquierdo asociada. Derrame pleural laminar derecho. Corazón con dilatación de cavidades derechas, de predominio auricular, sin variaciones categóricas. Arteria pulmonar de calibre normal. Aorta de calibre y trayecto normales. Arteria subclavia derecha aberrante, que presenta una fina imagen lineal hipodensa en el segmento proximal, que pudiera corresponder a pequeño flap de disección o a artefacto. No se han agregado adenopatías en mediastino ni en hilios pulmonares. Linfonodos cervicales bajos a izquierda de 10 mm, sin cambios. No se han agregado lesiones óseas destructivas. Burbujas de gas en el plano subcutáneo de la región pectoral izquierda. Nódulo sólido de 8 mm en el plano adiposo subcutáneo de la región pectoral derecha, de leve mayor tamaño (previo 6 mm). Pequeños nódulos tiroideos bilaterales.

Impresión:
Se ha agregado moderado derrame pleural izquierdo y laminar derecho. Dilatación de cavidades cardíacas derechas. Pequeño nódulo subcutáneo pectoral derecho, inespecífico. Arteria subclavia derecha aberrante, con fina imagen lineal hipodensa proximal, que pudiera corresponder a pequeño flap de disección o a artefacto por flujo.